TC de tórax
Hallazgos: Árbol traqueo-bronquial principal permeable. Pulmones adecuadamente insuflados, sin imágenes de condensación ni nódulos. Superficies pleurales y pericardio sin alteraciones. Corazón de tamaño normal. Grandes vasos mediastínicos de trayecto y calibre normales. Esófago de trayecto y calibre conservados. Linfonodos periaórticos de hasta 9 mm y subcarinales de hasta 13 mm. Esqueleto torácico sin alteraciones significativas.
Impresión: Examen sin hallazgos patológicos significativos.